Hallazgos:
Árbol traqueo-bronquial principal permeable. Grandes vasos mediastínicos de calibre y tamaño normal. Calcificaciones parietales aorticas. Pequeños focos pulmonares de atenuación en vidrio esmerilado de distribución periférica y de predominio en pulmón izquierdo. El mayor de 13 mm en LII (imagen 276). Pequeño foco de condensación lobulillar en lingula. No se observa derrame pleural ni neumotórax. Corazón de tamaño normal. Calcificaciones en arterias coronarias. Catéter doble lumen derecho con extremo distal en vena cava superior. Espondilosis dorsal. No observo lesiones óseas destructivas.

Impresión diagnóstica:
Pequeños focos pulmonares probablemente de naturaleza inflamatoria/infecciosa. Controlar.